TC de tórax
Descripción de hallazgos: Adecuado contraste de arteria pulmonar y ramas principales, sin evidenciarse defectos de llene que sugieran trombos pulmonares. El tronco de la arteria pulmonar mide actualmente 37 mm. (previamente 40 mm.). Las estructuras venosas del mediastino no muestran variaciones significativas, persistiendo el drenaje venoso pulmonar anómalo de los segmentos posteriores del lóbulo superior derecho en vena cava superior. Persiste de similar calibre el drenaje venoso pulmonar del lóbulo medio y lóbulo inferior derecho, permeables. Corazón aumentado de tamaño. Hipertrofia y dilatación de las cavidades derechas aunque el ventrículo derecho ha disminuido levemente su diámetro. Leve cantidad de líquido pericárdico. Aorta torácica de calibre conservado. Algunos linfonodos mediastínicos paratraqueales superiores derechos aumentados de tamaño hasta 12 mm. Vía aérea principal permeable. Persisten los signos de hipertensión pulmonar y el edema intersticial del pulmón derecho, especialmente de los segmentos posteriores del lóbulo superior, sin variaciones significativas. Han disminuidos los focos de relleno alveolar del lóbulo superior derecho y de los lóbulos inferiores, persistiendo atelectasias subsegmentarias, así como una atelectasia parcial del lóbulo medio. Derrame pleural derecho leve, de menor cuantía que en estudio previo. No se observa neumotórax. Resto del examen sin variaciones significativas.